Informe de TC de tórax
Hallazgos: Árbol traqueo-bronquial principal permeable. Pulmones adecuadamente insuflados, sin imágenes de condensación ni nódulos sólidos mayores a 3 mm No se observa derrame pleural ni neumotórax Superficies plurales y pericardio sin alteraciones. Corazón de tamaño normal. Grandes vasos mediastínicos de trayecto y calibre normales Aorta ascendente mide 34 mm, de diámetro, aorta descendente 25 mm y tronco de la arteria pulmonar levemente aumentado de diámetro mide 31 mm. Calcificaciones parietales marginales en cayado de la aorta, aorta abdominal y en la arteria coronaria derecha No se observan linfonodos mediastínicos aumentados de tamaño. Esqueleto torácico sin evidencias de fractura. En los cortes visibles de abdomen no se identifica neumoperitoneo
Impresión: Incipiente ateromatosis aortica y coronaria Leve dilatación de tronco de la arteria pulmonar